INFORME DE TC DE TÓRAX

HALLAZGOS:
Tráquea y bronquios principales de calibre conservado y permeables. Arco aórtico y vasos supraaórticos de calibre conservado y permeables. Tronco de arteria pulmonar de tamaño normal con dilatación de la rama lobar derecha hasta 24 mm de diámetro transverso. Corazón de tamaño normal con aumento de tamaño de la aurícula izquierda. No se observa derrame pericárdico. Linfonodos calcificados derechos. Parénquima pulmonar de adecuada transparencia. Pequeño nódulo en segmento basal lateral de 3 mm, calcificado. En el segmento medial del lóbulo medio se observa atelectasias lineales, bronquiectasias y bronquioloectasias por tracción asociado a engrosamiento pleural y presencia de estructuras vasculares transpleurales, ramas de la arteria frénica derecha. No se observa derrame pleural ni neumotórax. Hernia hiatal contiene fondo gástrico con leve dilatación del esófago proximal.

IMPRESIÓN DIAGNÓSTICA:
Hernia hiatal. Nódulo en lóbulo inferior derecho de aspecto benigno. Lesiones cicatriciales en el lóbulo medio asociado a circulación sistémica trasnspleural. Aumento de tamaño de la aurícula izquierda.